Tomografía computada de tórax
Hallazgos: Signos de hiperinsuflación pulmonar. Enfisema paraseptal en las regiones superiores con bulas de hasta 3 cm. de diámetro. Banda lineal cicatricial en el lóbulo superior izquierdo. En ambos pulmones se observan opacidades nodulares en vidrio esmerilado de distribución peribronquial con tamaños que varían entre 7 y 20 mm. En las regiones basales, subpleurales se observa focos de aumento de densidad en vidrio esmerilado asociado a reticulo intralobulillar, bronquiectasias por tracción y quistes pulmonares que tiene aspecto de focos de fibrosis. Superficies pleurales normales. Grandes vasos de calibre normal. Ateromatosis aórtica y de arterias coronarias. Corazón de tamaño normal. Linfonodos mediastínicos de tamaño normal, unos de ellos adyacentes a la carina aumentados de densidad. No se observan lesiones óseas.
Impresión: Enfisema pulmonar centro lobulillar y paraseptal con bulas en ambos pulmones. Signos de fibrosis en las regiones inferiores, que posiblemente estan relacionados con el uso de Amiodarona. Las opacidades en vidrio esmerilado de distribución peribronquial puede ¡corresponder también a focos de fibrosis focal como manifestación de neumonia organizada secundario a el uso Amiodarona. Ateromatosis aórtica y de arterias coronarias.